Informe de TC de tórax
Hallazgos: Examen técnicamente adecuado, con buena opacificación de la arteria pulmonar y sus ramas. Múltiples defectos de llene compatibles con tromboembolismo pulmonar masivo, que compromete ambos pulmones en forma multisegmentaria. Tronco de la arteria pulmonar de 26 mm de diámetro. Relación VD/VI < 1. Ambos valores en rango normal. Placas ateromatosas calcificadas a nivel de aorta. No se observan linfonodos mediastínicos aumentados de tamaño. Corazón de tamaño normal. Superficies pleurales y pericardio sin alteraciones. Árbol traqueo-bronquial principal permeable. Pulmones adecuadamente insuflados, sin imágenes de condensación ni nódulos. Esqueleto torácico sin lesiones.
Impresión: Tromboembolismo pulmonar masivo, con compromiso multisegmentario bilateral, sin signos de hipertensión pulmonar ni sobrecarga de ventrículo derecho. Ateromatosis aórtica.